Tomografía computada de tórax
Descripción de hallazgos: Árbol traqueo-bronquial principal permeable. No se observa imágenes de condensación. Persiste sin variaciones el nódulo del segmento basal lateral del LID de 4 mm (imagen 216). No han aparecido nuevos nódulos. Superficies pleurales y pericardio sin alteraciones. Corazón de tamaño normal. Grandes vasos mediastínicos de trayecto y calibre normales. No se observa linfonodos mediastínicos aumentados de tamaño. Esqueleto torácico sin lesiones infiltrativas evidentes. Reservorio de quimioterapia pectoral derecho, con catéter cuyo extremo distal se ubica en vena cava superior.
Impresión: Pequeño nódulo pulmonar derecho, inespecífico, sin variaciones.